Informe de TC de tórax

Hallazgos:
Vía aérea principal permeable. No se observaron focos de condensación ni nódulos pulmonares de carácter sospechoso. Tampoco derrame pleural. Glándula tiroides heterogénea, con nódulos hipodensos bilaterales, levemente aumentada de tamaño. Grandes vasos mediastínicos permeables y de calibre conservado. Extensas placas de ateroma calcificadas parietales aórticas y en troncos supraaórticos, especialmente en el origen de la arteria subclavia izquierda. Corazón de tamaño conservado. Calcificaciones en arterias coronarias. No se observa derrame pericárdico. No se identificaron adenopatías ni lesiones óseas de carácter agresivo.

Impresión diagnóstica:
Ateromatosis aortocoronaria y de troncos supraaórticos. Bocio nodular.